Tomografía computada de tórax
Hallazgos: Examen técnicamente adecuado, con buena opacificación de la arteria pulmonar y sus ramas. No se observan defectos de llene en el árbol arterial pulmonar compatibles con trombos. Tronco de la arteria pulmonar de 30 mm de diámetro. Aumento del calibre de las ramas segmentarias y subsegmentarias de la arteria pulmonar en ambos campos pulmonares. Cámaras cardiacas de tamaño conservado, con relación VD/VI < 1. El parénquima pulmonar muestra múltiples consolidaciones de relleno alveolar de opacidades en vidrio esmerilado parcialmente confluentes con engrosamiento de septos interlobulillares, conformando imágenes de (empedrado) en el lóbulo superior derecho. Mayor compromiso en el tercio medio y bases pulmonares con respeto de los ápices y de recesos costofrénicos. No se visualizan imágenes de cavitación. Grandes vasos mediastínicos sin alteraciones. No se observan linfonodos mediastínicos aumentados de tamaño. Árbol traqueo-bronquial principal permeable. Bronquiectasias cilíndricas bilaterales Esqueleto torácico sin lesiones traumáticas ni infiltrativas evidentes.
Impresión: Examen sin evidencias de tromboembolismo pulmonar. Condensaciones pulmonares difusas bilaterales con predominio central en vidrio esmerilado, dentro del diagnóstico diferencial considerar hemorragia alveolar (dado antecedente clínico de la paciente), edema pulmonar agudo, siendo mucho menos probable etiología infecciosa por germen atípico. Signos de hipertensión pulmonar.